Tomografía computada de tórax
Hallazgos: Adecuada expansión de ambos campos pulmonares. Parénquima pulmonar de densidad conservada, no observando focos de condensación ni masas. Los nódulos pulmonares preexistentes no han variado de tamaño. No han aparecido nuevos nódulos pulmonares. No se observa engrosamiento intersticial. Tráquea y bronquios principales de calibre y trayecto conservado. Grandes vasos mediastínicos de calibre y trayecto conservados. Cámaras cardiacas de tamaño normal. No se observan adenopatías mediastínicas. Nódulo tiroideo derecho de 18 mm de diámetro, hipodenso. No se observa derrame pleural ni neumotórax. Expansor cutáneo en lecho mamario izquierdo con reservorio en región pectoral.
Impresión diagnóstica: Nódulos pulmonares bilaterales de naturaleza indeterminada, estables en tamaño.